TC de tórax

Hallazgos:
Examen técnicamente adecuado, con buena opacificación de la arteria pulmonar y sus ramas. Aorta sin evidencias de disección ni hematoma mural. Prótesis de aorta ascendente, sin dilataciones aneurismáticas en su vecindad ni alteraciones del tejido circundante. El origen de las arterias coronarias está permeable. Troncos supraaórticos permeables, de trayecto y calibre normales. Aorta descendente de calibre normal. No se observan defectos de llene endovasculares en el árbol arterial pulmonar compatibles con trombos. El tronco de la arteria pulmonar mide 19 mm de diámetro. Árbol traqueo-bronquial principal permeable. No se observan imágenes de condensación. Discretos signos de enfisema paraseptal y centrolobulillar, sin variación. Han disminuido las densidades micronodulares de los lóbulos superiores. Superficies pleurales y pericárdicas sin alteraciones. En la actualidad, no se observa derrame pericárdico. No se observan linfonodos mediastínicos aumentados de tamaño. Esqueleto torácico sin lesiones de aspecto agresivo. Alambre de esternotomía continuos y bien alineados. Electrodos epicárdicos.

Impresión:
Control de pseudoaneurisma de la aorta ascendente operado sin evidencias de complicación vascular y sin variaciones respecto a estudio previo. Leve enfisema pulmonar.